Hallazgos:
Vía aérea principal permeable. No se observa imágenes de condensación. Algunos nódulos pulmonares bilaterales de hasta 4 mm. No se observa derrame pleural ni neumotórax. Grandes vasos mediastínicos de trayecto y calibre normales. Corazón de tamaño normal. No se observa linfonodos mediastínicos mayores de 10 mm.

Impresión:
Pequeños nódulos pulmonares bilaterales de naturaleza indeterminada.